Hallazgos: Examen técnicamente adecuado, con buena opacificación de la arteria pulmonar y sus ramas. No se observan defectos de llene en el árbol arterial pulmonar compatibles con trombos. Tronco de la arteria pulmonar de 28 mm de diámetro. Cámaras cardiacas de tamaño conservado, con relación VD/VI < 1. No se observa derrame pericárdico. Vena yugular interna derecha disminuida de calibre, compatible con trombosis crónica. Ateromatosis calcificada aortocoronaria. Adenopatía de 13 mm hiliar izquierda, adyacente al esófago. Derrame pleural laminar bilateral. Árbol traqueo-bronquial principal permeable, con contenido traqueal que presenta algunas burbujas en su interior, sugerente de secreciones. Atelectasias parciales en ambas bases pulmonares. Nódulos centrolobulillares en vidrio esmerilado, predominantemente en lóbulo inferior derecho y en menor cuantía en lóbulo medio. Fractura de aspecto antiguo de la apófisis espinosa de T11. Cambios degenerativos de columna dorsal. Catéter venoso yugular derecho, con extremo distal en vena cava superior. Sonda enteral con extremo distal infradiafragmático. Nódulo hipodenso de 11 mm en el istmo tiroideo. Masa de aspecto neoplásico con algunas calcificaciones en su interior, centrada en el lóbulo tiroideo izquierdo.
Impresión diagnóstica: Examen sin evidencias de tromboembolismo pulmonar. Signos de trombosis crónica de la vena yugular interna derecha. Ateromatosis aortocoronaria. Adenopatía hiliar izquierda. Derrame pleural laminar bilateral. Atelectasias parciales de los lóbulos inferiores. Signos de bronquiolitis infecciosa del lóbulo inferior derecho. Fractura de la apófisis espinosa de T11, de aspecto antiguo. Masa tiroidea izquierda, de aspecto neoplásico. Se sugiere estudio dirigido.